Tomografía computada de tórax

Hallazgos:
Arbol traqueo bronquial principal permeable. En este control se hace evidente un pequeño aumento del derrame pleural izquierdo, con aparición de leve derrame pleural derecho. El derrame pleural izquierdo es de mayor densidad que el derecho, impresiona estar en el contexto de contenido hemático en degradación. El derrame ha aumentado levemente al comparar con examen previo. Pequeñas condensaciones de aspecto atelectásico del parénquima pulmonar adyacente al derrame pleural. No se observan otros focos de condensación. Linfonodos mediastínicos de tamaño conservado. Corazón de tamaño normal. Grandes vasos mediastínicos permeables, de calibre conservado.

Impresión:
Control de herida penetrante toraco-abdominal, con leve aumento del derrame pleural izquierdo, que impresiona ser de características hemáticas, sin evidencias de sangrado activo. Se hace evidente leve derrame pleural derecho. Resto del examen sin cambios.